TC de tórax
Descripción de hallazgos: Aorta torácica de calibre y trayecto conservados en todos sus segmentos. Presenta placas de ateroma desde arco aórtico a distal, algunas calcificadas. Ateromatosis cálcica coronaria, tronco braquiocefálico y en raíz de las arterias carótida común y subclavia izquierdas. Medidas de la aorta: Segmento Medida (mm) Anillo valvular aórtico 21 Porción sinusal 33-34-36 Unión sino-tubular 27 Aorta ascendente proximal 31 Aorta ascendente distal 30 Arco aórtico transverso 28 Arco aórtico distal 28 Istmo 28 Aorta descendente 27 Aorta infradiafragmática 25 Aorta a la altura del tronco celíaco 24 Aorta a la altura de la arteria mesentérica superior 24 Aorta a la altura de las arterias renales 22 Aorta infrarrenal 21 El tronco de la arteria pulmonar mide 20 mm de diámetro. Corazón de tamaño normal. Nacimiento anómalo de la coronaria izquierda desde el seno coronariano derecho con trayecto entre el tracto de salida del VD y la raíz aórtica. En la región interventricular anterior se divide en DA y circunfleja. Linfonodos mediastínicos e hiliares de tamaño normal. Superficie pleural y pericardio sin alteraciones. Árbol traqueo-bronquial principal permeable, con algunas secreciones en bronquio derecho. No se observan imágenes de condensación. Moderado enfisema paraseptal y centrolobulillar bilateral, de predominio superior. Opacidades en vidrio esmerilado periférico de predominio basal y posterior, con algunas bronquiolectasias basales bilaterales. Escasas opacidades nodulares. No se observan nódulos mayores de 5 mm. Pequeño nódulo tiroideo derecho hipodenso de 3 mm. Lesión ósea bien definida del arco posterior de la sexta costilla derecha, de aspecto no agresivo.
Impresión diagnóstica: Examen sin evidencia de aneurisma aórtico. Aterosclerosis aórtica y coronaria. Nacimiento anómalo de la coronaria izquierda desde el seno coronario derecho. Enfisema pulmonar moderado. Signos enfermedad pulmonar intersticial con algunos hallazgos que pueden sugerir fibrosis. Puede corresponder a una enfermedad intersticial relacionada al tabaco. Se sugiere controlar.